TC DE TÓRAX

DESCRIPCIÓN DE HALLAZGOS:
Examen técnicamente adecuado, con buena opacificación del tronco arterial pulmonar y sus ramas. No hay defectos de llene categorico sugerente de trombo. No se reconocen otros defectos de llene intraluminales del árbol arterial pulmonar. Cámaras cardíacas de tamaño conservado, con relación VD / VI menor a 1. Grandes vasos mediastínicos de trayecto y calibre normales. Como variante atómica se identifica origen común de la arteria braquiocefálica derecha y la AC izquierda. Ateromatosis aórtica de vasos supraaórticos. Pleural y pericardio sin alteraciones. No se identifican linfonodos mediastínicos ni hiliares mayores de 10 mm. Tráquea y bronquios principales permeables. No se identifican focos de condensación pulmonar. Nódulo pulmonar de 5 mm en el segmento posterior del lóbulo superior derecho (imagen 116). Esqueleto torácico sin lesiones traumáticas ni de aspecto infiltrativo.

IMPRESIÓN:
Estudio sin evidencias de tromboembolismo pulmonar. Nódulo pulmonar aislado, aspecto inespecífico.